Hallazgos: Examen técnicamente adecuado, con buena opacificación de la arteria pulmonar y sus ramas. No se observan defectos de llene en el árbol arterial pulmonar compatibles con trombos. Tronco de la arteria pulmonar de 33 mm de diámetro. Cámaras cardiacas aumentadas de tamaño, a expensas de las cámaras cardíacas izquierdas. Grandes vasos mediastínicos sin alteraciones. No se observan linfonodos mediastínicos aumentados de tamaño. Derrame pleural bilateral, mayor a derecha. Pericardio sin alteraciones. Ateromatosis cálcica parcialmente calcificadas de las arterias coronarias. Árbol traqueo-bronquial principal permeable. Pulmones adecuadamente insuflados, sin imágenes de condensación ni nódulos. Esqueleto torácico sin lesiones.
Impresión: Examen sin evidencias de tromboembolismo pulmonar. Leve derrame pleural bilateral, mayor a derecha. Cardiomegalia Leve dilatación del tronco de la arteria pulmonar. Ateromatosis cálcica de las arterias coronarias.